TOMOGRAFÍA COMPUTADA DE TÓRAX
ANTECEDENTES: CA de colon en control.
DESCRIPCIÓN DE HALLAZGOS: Nódulo sólido de 9 de diámetro en el segmento basal lateral del lóbulo inferior izquierdo (imagen 191). En control anterior medía 3 mm. Nódulo de 3 mm adosado a la superficie pleural en el lóbulo inferior derecho, sin cambios (imagen 154) Tráquea y bronquios principales permeables. Estructuras vasculares mediastínicas de trayecto y calibre normales. No se observa linfonodos mediastínicos aumentado de tamaño. Corazón de tamaño normal. Pericardio fino.
IMPRESIÓN: Nódulo sólido del lóbulo inferior izquierdo con incremento significativo de su tamaño, compatible con lesión secundaria.